Descripción de hallazgos: Vía aérea principal permeable. Han disminuido significativamente los focos de condensación y de vidrio esmerilado parcheados bilaterales, sólo persiste tenue vidrio esmerilado de en su lugar, especialmente a derecha. Fino retículo periférico y de leve predominio basal, asociado a bronquiolectasias por tracción, sin panal, con pequeños en engrosamientos pleuroparenquimatosos en los lóbulos superiores, no ha cambiado significativamente. No han aparecido nódulos de carácter sospechoso. Corazón y vasos del mediastino sin cambios. No se observa derrame pleural ni pericárdico. Hernia hiatal por deslizamiento. Linfonodos mediastínicos e hiliares de tamaño normal. Irregularidad de la cortical externa del quinto arco costal anterior derecho. El resto del estudio sin cambios.
Impresión: Resolución significativa de los focos de condensación y en vidrio esmerilado bilaterales. Cambios fibróticos pulmonares estables. Restos sin variaciones.